Informe de TC de tórax

Descripción de hallazgos:
Tráquea y bronquios de calibre normal, permeables. Pequeño foco de relleno alveolar y vidrio esmerilado peribroncovascular en segmentos lingulares. No se identifican otras áreas de condensación ni nódulos pulmonares de aspecto sospechoso. No se observa derrame pleural. Corazón de tamaño normal. Pericardio fino, sin derrame. Arteria pulmonar de 29 mm. Aorta torácica de calibre y trayecto normales. Tronco vasculares supraaórticos de configuración y trayecto habitual. Catéter yugular derecho con extremo distal en unión cavo atrial. No se identifican adenopatías mediastínicas ni axilares. No se observan lesiones óseas destructivas evidentes en esqueleto torácico. Signos tomográficos de anemia.

Impresión:
Foco de relleno alveolar lingular de aspecto inflamatorio infeccioso - infeccioso. Dado antecedentes parece menos probable un foco de hemorragia pulmonar.